INFORME DE TC DE TÓRAX

DESCRIPCIÓN DE HALLAZGOS:
Adecuado contraste de arteria pulmonar y ramas principales. No se observa defectos de llene sugerentes de trombos. El tronco de la arteria pulmonar mide 20 mm. Corazón de tamaño normal, con una relación ventrículo derecho-ventrículo izquierdo menor a uno. Aorta permeable y de calibre normal, con algunas placas de ateroma parietales y en troncos supraaórticos. Vía aérea principal permeable. Persiste foco de condensación en segmento posterior del lóbulo superior derecho, de leve menor tamaño que en examen previo. Opacidades nodulares pulmonares bilaterales de hasta 4 mm, algunas de ellas periféricas con distribución en árbol en brote. Tenues opacidades en vidrio esmerilado peribroncovasculares en el lóbulo inferior izquierdo. No se observa derrame pleural ni neumotórax. No se observan linfonodos hiliares y mediastínicos mayores de 10 mm.

IMPRESIÓN DIAGNÓSTICA:
Examen sin evidencias de tromboembolismo pulmonar. Foco de condensación persistente en el lóbulo superior derecho. Algunos signos de bronquiolitis. Ateromatosis cálcica aórtica y de troncos supraaórticos.